Tomografía computada de tórax
Hallazgos: Marcapaso en región pectoral izquierda, con extremos distales en aurícula y ventrículo derechos. Tráquea y bronquios principales permeables y de calibre normal. Múltiples nódulos bilaterales de bordes bien definidos, que miden entre 6 y 17 mm, los de mayor tamaño en segmento basal lateral del lóbulo inferior derecho de 17 mm (imagen 189) y en segmentos superior y basal posterior del lóbulo inferior izquierdo, ambos de 15 mm (imagen 141 y 205). No se observa derrame pleural. Numerosas adenopatías mediastínicas de hasta 14 mm. Adenopatía en la cadena mamaria derecha. Adenopatías axilares bilaterales de hasta 15 mm. Aorta torácica de trayecto y calibre conservado. Aumento calibre del tronco de la arteria pulmonar, mide 31 mm. Corazón de tamaño normal. Ateromatosis aórtica con algunas placas calcificadas. Cambios degenerativos de columna vertebral.
Impresión diagnóstica: Nódulos pulmonares bilaterales compatibles con implantes secundarios. Adenopatías mediastínicas, axilares y de la cadena mamaria derecha. Aumento de calibre de la arteria pulmonar. Ateromatosis aórtica.